Informe de TC de tórax
Descripción de hallazgos: Árbol traqueo-bronquial principal permeable. Pulmones adecuadamente insuflados, sin imágenes de condensación ni nódulos sospechosos. Granuloma calcificado en la língula. Superficies pleurales y pericardio sin alteraciones. Corazón de tamaño normal. Grandes vasos mediastínicos de trayecto y calibre normales. Incipientes placas ateromatosas calcificadas en el arco aórtico y aorta descendente. No se observan linfonodos mediastínicos aumentados de tamaño. Linfonodos calcificados paraaórtico e hiliar izquierdo. Esqueleto torácico sin lesiones traumáticas ni destructivas evidentes.
Impresión diagnóstica: Examen sin evidencia de diseminación de primario conocido en el tórax.